TOMOGRAFÍA COMPUTADA DE TÓRAX
HALLAZGOS: Artefactos de movimiento que degrada la calidad de la imagen. Árbol traqueo-bronquial principal permeable. Pulmones adecuadamente insuflados, con foco de condensación en LII. Superficies pleurales y pericardio sin alteraciones. Corazón de tamaño normal. Aumento de calibre de arteria pulmonar, mide 33 mm. El resto de los grandes vasos mediastínicos de trayecto y calibre normales. Placas de ateroma calcificadas aorticas. No se observan linfonodos mediastínicos aumentados de tamaño. Cambios degenerativos multisegmentarios en columna dorsal. Incidentalmente se observa la vesícula biliar con cálculos calcificados en su interior.
IMPRESIÓN DIAGNÓSTICA: Foco de condensación en LII. Colelitiasis. Ateromatosis cálcica aórtica.